Informe de TC de tórax
Hallazgos: Árbol traqueo-bronquial principal permeable. Pulmones parcialmente insuflados, con áreas parcheadas con densidad en vidrio esmerilado, de predominio en lóbulos superiores. Se observan algunas opacidades de aspecto atelectásico también en lóbulos superiores. Pequeños nódulos menores 4 mm en LSD. . Superficies pleurales y pericardio sin alteraciones. Corazón de tamaño normal. Grandes vasos mediastínicos de trayecto y calibre normales. Algunas placas calcificadas en arco aórtico. No se observan linfonodos mediastínicos aumentados de tamaño. Esqueleto torácico sin lesiones. La articulación glenohumeral derecha presenta calcificaciones.
Impresión: Opacidades bilaterales con densidad en vidrio esmerilado, probablemente de etiología infecciosa. Ateromatosis aórtica. Calcificacion periarticular hombro derecho.